Informe de TC de tórax

Descripción de hallazgos:
Tráquea y bronquios de calibre normal, permeables. Nódulos en vidrio esmerilado en lóbulo superior derecho, lóbulo medio y, en menor medida en los lóbulos inferiores, de hasta 4 mm que no han variado respecto del control previo. Nódulo sólido en el segmento basal lateral del lóbulo inferior derecho de 4 mm, sin variación. No han aparecido otros nódulos. No se han agregado áreas de condensación. Trazas de enfisema centrolobulillar. No se observa derrame pleural. Corazón de tamaño normal. Arteria pulmonar de calibre normal. Aorta calibre normal. Escasas calcificaciones parietales aórticas. No se identifica adenopatías en mediastino. Reservorio subcutáneo pectoral izquierdo con extremo de catéter en vena braquiocefálica ipsilateral. No se han agregado lesiones óseas destructivas.

Impresión diagnóstica:
Pequeños nódulos pulmonares bilaterales, estables. Mínimo enfisema centrolobulillar. Ateromatosis aórtica.